Informe de TC de tórax

Hallazgos:
Traquea y bronquios principales permeables. Aorta y arteria pulmonar de trayecto y calibre normal. No se observa linfonodos mediastínicos aumentados de tamaño Escasas densidades centrolobulillares y en vidrio esmerilado en los lobulos superiores, de distibucion más bien periférica y asociadas a algunas densidades reticulares perifércias. No se obsrva panal . No se observa focos de condensación. Camaras cardiacas de tamaño normal. Adelgazamiento e hipodensidad del ápex del V I. compatible con secuela de infarto. Sten en DA. Hernia hiatal con ascenso del fondo y parte del cuerpo gástrico.

Impresión:
Hernia hiatal con ascenso gástrico. Enfermedad pulmonar leve, posiblemente relacionada a hábito tabáquico